TOMOGRAFÍA COMPUTADA DE TÓRAX
HALLAZGOS: Árbol tráqueo bronquial principal permeable. En el parénquima pulmonar no observo nódulos, áreas de condensación, ni signos de compromiso intersticial. Hay algunas opacidades basales gravitatorias dependientes bilaterales, que se revierten en posición prono. No hay adenopatías mediastínicas. Aorta y arteria pulmonar de calibre normal. Corazón de tamaño normal, no observo alteraciones pericárdicas.
IMPRESIÓN DIAGNÓSTICA: Tomografia computada de tórax sin hallazgos de significado patolótico.